TC de tórax
Descripción de hallazgos: Adecuado contraste de arteria pulmonar y ramas segmentarias. No se observan imagen de aneurisma, extravasacion de contraste , ni defectos de llene sugerentes de trombos. Arteria pulmonar aumentada de calibre, mide 34 mm en el tronco. Corazón aumentado de tamaño, con crecimiento biauricular, sin desviación de septo y con relación VD/VI menor a 1. Leve derrame pericárdico. Aorta permeable y de calibre normal. Como variante anatómica, existe origen aberrante de arteria subclavia izquierda. Árbol tráqueo-bronquial principal permeable. Focos de condensación con disminución de volumen que compromete los segmentos basales mediales y posteriores del lóbulo inferior derecho. Persiste leve engrosamiento septal y algunas opacidades en vidrio esmerilado bilaterales. No se demuestra evidencia de fibrosis pulmonar intersticial. Derrame pleural bilateral, moderado a derecha y leve a izquierda. Cicatriz parenquimatosa con enfisema y bronquiectasias adyacentes , de 7 mm , en segmento basal posterior del lóbulo inferior derecho. Adenopatías paratraqueales superiores e inferiores, de hasta 13 mm.
Impresión: Examen sin evidencias de tromboembolismo pulmonar. Signos de edema pulmonar, con derrame pleural bilateral mayor a derecha sin variaciones significativas respecto a examen previo. Condensación atelectásica basal derecha. Dilatación de arteria pulmonar, sin evidencia de aneurismas. Cardiomegalia con aumento de tamaño biauricular. Adenopatías mediastínicas.